TC de tórax
Hallazgos: Vía aérea principal permeable. No se observa focos de condensación. Múltiples densidades nodulares centrolobulillares en vidrio esmerilado bilaterales, asociadas a opacidades en vidrio esmerilado de distribución en parche y patrón de atenuación en mosaico, sin variaciones significativas. . No se observa derrame pleural. Severa cardiomegalia y leve derrame pericárdico sin variaciones. El tronco de la arteria pulmonar mide aproximadamente 40 mm. Resto de los vasos mediastínicos de calibre normal. Algunos linfonodos mediastínicos de hasta 12 mm, sin cambios.
Impresión: Signos de hipertensión pulmonar. Severa cardiomegalia y leve derrame pericárdico sin cambios.